TOMOGRAFÍA COMPUTADA DE TÓRAX

DESCRIPCIÓN DE HALLAZGOS:
Traquea y bronquios principales permeables. Bronquiectasias en el segmento anterior del lóbulo superior izquierdo, língula y segmento medial del lóbulo medio. En ambos lóbulos se observan áreas de ocupación del espacio aéreo de ubicación periférica asociadas a dilatación bronquial y opacidades lineales con aspecto de proceso cicatricial. Una de estas condensaciones en ubicación periférica algo más anterior e inferior puede corresponder a un foco de condensación reciente. En el lóbulo inferior izquierdo se observa una condensación de ubicación periférica en el segmento anteromedial, lateral y posterior, asociado a pequeños nódulos con morfología de árbol en brote, dilatación y engrosamiento de paredes bronquiales. Leve derrame pleural izquierdo. Dilatación aislada de bronquio para el segmento posterior del lóbulo inferior derecho. Grandes vasos de configuración y calibre normal. Corazón de tamaño normal. Dilatación de arterias bronquiales. Linfonodos mediastínicos levemente aumentados de tamaño en la región subcarinal y paratraqueales superiores, no mayores de 10 mm. Glándulas suprarrenales normales. Pequeña lesión focal hepática, hipodensa de 9 mm que puede corresponder a un quiste. Bazo aumentado de tamaño.

IMPRESIÓN DIAGNÓSTICA:
Lesiones de aspecto cicatricial en ambos lóbulos superiores. Bronquiectasias bilaterales. Condensación de aspecto neumónico en el lóbulo inferior izquierdo, asociado a leve derrame pleural. Dilatación de arterias bronquiales que impresionan estar en el contexto del proceso cicatricial y bronquiectasias visibles. Pequeña lesión focal hepática inespecífica que podría corresponder a un quiste. Esplenomegalia.